Tomografía computada de tórax
Hallazgos: Árbol traqueo-bronquial principal permeable. Parénquima pulmonar sin imágenes de condensación. Opacidades en banda y en vidrio esmerilado en los segmentos posteriores del LID, asociadas a disminución de volumen y leve retracción de bronquios a este nivel. Pequeños nódulos de hasta 4 mm pulmonares derechos (imágenes 34, 96 y 116). Leve enfisema centrolobulillar de predominio en ambos lóbulos superiores. Corazón de tamaño normal. No se observa derrame pericárdico. Aorta ascendente de 41 mm. Origen directamente de la aorta, entre la carótida común y subclavia izquierdas, de la arteria vertebral ipsilateral. No se observan linfonodos mediastínicos aumentados de tamaño. No se observa derrame pleural. Esqueleto torácico sin lesiones destructivas.
Impresión: Los hallazgos descritos en el LID impresionan de aspecto secuelar. Pequeños nódulos pulmonares derechos de aspecto indeterminado. Leve enfisema pulmonar . Leve dilatación de aorta ascendente.